Hallazgos:
Tráquea y bronquios permeables y de calibre conservado. No se observan focos de condensación. Granuloma calcificado en el lóbulo superior derecho. Superficies pleurales normales. Grandes vasos de configuración y calibre conservado. Corazón de tamaño normal. No se observan linfonodos hiliares o mediastínicos aumentados de tamaño. Pequeño tráqueocele derecho. Glándulas suprarrenales normales.

Impresión:
Pequeño granuloma calcificado derecho. No se observan otros hallazgos.